Hallazgos: Árbol traqueo-bronquial principal permeable. Pulmones adecuadamente insuflados, sin imágenes de condensación ni nódulos. Algunas opacidades en vidrio esmerilado parecheadas en el segmento basal posterior del LII, podrían ser de origen inflamatorio infeccioso. Superficies pleurales y pericardio sin alteraciones. Corazón de tamaño normal. Grandes vasos mediastínicos de trayecto y calibre normales. No se observan linfonodos mediastínicos aumentados de tamaño. Espondilosis dorsal.
Impresión: Opacidades en vidrio esmerilado parecheadas en el LII, podrían ser de origen inflamatorio infeccioso.